TC de tórax

Hallazgos:
Examen técnicamente adecuado, con buena opacificación de la arteria pulmonar y sus ramas. No se observan defectos de llene en el árbol arterial pulmonar compatibles con trombos. Tronco de la arteria pulmonar de 29 mm de diámetro. Cámaras cardiacas de tamaño conservado, con relación VD/VI < 1. Grandes vasos mediastínicos sin alteraciones. Árbol traqueo-bronquial principal permeable. No se observan focos de condensación. Múltiples nódulos pulmonares sólidos, bilaterales, de distribución aleatoria el de mayor tamaño de 32 mm en el lóbulo medio, de mayor tamaño y número respecto a examen previo. Adenopatías paratraqueal derecha, subcarinal y paraesofágica. No se observa derrame pleural ni pericárdico. Esqueleto torácico sin lesiones.

Impresión:
Examen sin evidencias de tromboembolismo pulmonar. Nódulos pulmonares sólidos, bilaterales, de mayor tamaño y número respecto a examen previo, asociados a adenopatías mediastínicas, compatibles con compromiso metastásico.